Descripción de hallazgos: Vía aérea principal permeable. Leve dilatación bronquiolar en el lóbulo inferior derecho e imagen de impactación mucosa en segmento medial del lóbulo medio. Lobectomía inferior izquierda con ascenso del hemidiafragma ipsilateral. No se observa focos de condensación. El nódulo de mayor tamaño corresponde a un nódulo sólido de 7 mm en la língula (imagen 216) y el resto de los nódulos son bilaterales y menores de 5 mm, manteniéndose todos estables en número y densidad. Dos nódulos sólidos parcialmente calcificados en segmentos posterior del lóbulo superior derecho y en el aspect medial de la língula, sin cambios. Trazas de enfisema centrolobulillar, estable. Líquido pleural laminar residual izquierdo. Grandes vasos mediastínicos de calibre conservado. Placas ateromartosas parcialmente calcificadas en arco y aorta descendente. Corazón de tamaño normal. Pericardio fino, sin derrame. Linfonodos mediastínicos sin cambios y no mayores de 10 mm, los más significativos prevasculares. Pequeña hernia hiatal por deslizamiento. Esqueleto torácico sin lesiones infiltrativas.
Impresión: Nódulos pulmonares bilaterales, estables. Trazas de enfisema pulmonar. Lobectomía inferior izquierda y ascenso del hemidiafragma. Leve ateromatosis aórtica. Pequeña hernia hiatal.